Tomografía computada de tórax
Hallazgos: Cánula de Traqueostomía bien posicionada. Árbol tráqueo bronquial principal permeable. Condensación asociada a disminución de volumen que compromete los segmentos basales del lóbulo inferior a derecha y el lóbulo inferior izquierdo. Derrame pleural bilateral moderado, sin realce de las hojas pleurales ni evidencia tomográfica de loculación. Pequeños focos de relleno alveolar periférico en lóbulo superior derecho. Aorta torácica de calibre normal. Arteria pulmonar permeable, de calibre conservado. Imagen de stent en arterias coronarias descendente anterior y circunfleja. Corazón de tamaño normal. Derrame pericárdico laminar. Adenopatías de hasta 8 a 10 mm en la región subcarinal. Sonda de alimentación por esofágico torácico con extremo distal dirigido hacia el abdomen. No observo neumotórax. Vía venosa subclavia derecha con extremo distal a nivel de vena cava superior.